Tomografía computada de tórax
Hallazgos: Tráquea y bronquios principales permeables y de calibre conservado. En el segmento lateral del lóbulo inferior derecho persiste un nódulo de 8 mm, sin cambios al comparar con estudio previo. Opacidades lineales de aspecto residual en el lóbulo inferior izquierdo asociado a bronquios con ocupación de su lumen por secreciones. No se observa aparición de nuevos nódulos ni focos de condensación. Superficies pleurales normales. Grandes vasos de configuración y calibre conservado. Ateromatosis aórtica y de arterias coronarias. Corazón de tamaño normal. No se observa linfonodos hiliares o mediastínicos aumentados de tamaño. En la región tiroidea se observan al menos dos nódulos de 1.3 cm aproximadamente.
Impresión diagnóstica: Nódulo pulmonar basal derecho, sin cambios al comparar con estudio previo. Opacidades de aspecto cicatricial en pulmón izquierdo. Ateromatosis aórtica y de arterias coronarias. Nódulos en la región tiroidea.